TOMOGRAFÍA COMPUTADA DE TÓRAX
HALLAZGOS: Se ha agregado un foco de condensación de base subpleural en segmento basal lateral del lóbulo inferior izquierdo, asociado a vidrio esmerilado periférico. Los restantes focos de relleno alveolar perihiliares descritos en examen previo se han resuelto. Persisten las tenues áreas de opacidad en vidrio esmerilado bilateral en lóbulos superiores y el discreto engrosamiento intersticial periférico subpleural, sin cambios significativos. Dilatación de algunos bronquios adyacentes al hilio izquierdo, sin variación. No se han agregado nódulos pulmonares sospechosos. Leve enfisema pulmonar paraseptal. No se observa derrame pleural ni pericárdico. Corazón de tamaño normal. Menor densidad del pool vascular comparativamente al miocardio, como signo tomográfico de anemia. Aorta de calibre y trayecto normales, con placas calcificadas parietales. Aumento de tamaño de un linfonodo paratraqueal superior derecho, que actualmente mide de 7 mm, posiblemente reactivo. Glándula tiroides de aspecto heterogéneo, sin cambios. Se ha retirado catéter venoso yugular derecho. No se han agregado lesiones óseas en esqueleto torácico
IMPRESIÓN: En control actual se ha agregado nuevo foco de condensación en lóbulo inferior izquierdo. Resolución de pequeños focos de relleno alveolar hiliares bilaterales, persistiendo las tenues opacidades en vidrio esmerilado en lóbulos superiores. Resto de examen sin cambios.